TOMOGRAFÍA COMPUTADA DE TÓRAX
HALLAZGOS: Vía aérea traqueo bronquial permeable. Escasas imágenes de enfisema centrolobulillar. En LSD (imagen 48) se observa pequeña densidad irregular periférica de 5 mm de diámetro con pequeña formación quística adyacente. Superficies pleurales y pericárdicas sin alteraciones. Corazón de tamaño normal. Grandes vasos de calibre y trayecto normal. No se observan linfonodos mediastínicos mayores a 10 mm. Esqueleto toracico sin alteraciones destructivas.
IMPRESIÓN: Enfisema pulmonar leve. Pequeña opacidad de naturaleza indeterminada en el lobulo superior derecho. Se sugiere control.